Informe de TC de tórax
Hallazgos: Examen técnicamente adecuado, con buena opacificación de la arteria pulmonar y sus ramas. Defectos de llene en el árbol arterial pulmonar compatibles con trombos en las ramas para el lóbulo suprior derecho, segmento basal posterior y lateral derechos, lóbulo superior izquierdo y segmentos basales lateral y posterior del LII. Tronco de la arteria pulmonar de 28 mm de diámetro. Cámaras cardiacas de tamaño conservado, con relación VD/VI < 1. Grandes vasos mediastínicos sin alteraciones. No se observan linfonodos mediastínicos aumentados de tamaño. Superficies pleurales y pericardio sin alteraciones. Árbol traqueo-bronquial principal permeable. Pulmones adecuadamente insuflados, sin imágenes de condensación ni nódulos mayores de 4mm. Enfisema pulmonar bilateral centrolobulillar, de predominio en lóbulos superiores. Fracturas costales bilaterales antiguas, con signos de consolidación.
Impresión: Tromboembolismo pulmonar agudo multisegmentario, sin signos de sobrecarga derecha. Enfisema pulmonar centrolobulillar.